Informe de TC de tórax
Hallazgos: Examen técnicamente adecuado, con buena opacificación de la arteria pulmonar y sus ramas. No se observan defectos de llene en el árbol arterial pulmonar compatible con trombos. Tronco de la arteria pulmonar de 31 mm de diámetro. Cardiomegalia. Engrosamiento del septo interventricular de hasta 17 mm de espesor. Grandes vasos mediastínicos de trayecto y calibre normales. Adenopatías paraaórticas, paratraqueales derechas y subcarinales de hasta 13 mm de diámetro menor, de aspecto reactivo. Árbol traqueo-bronquial principal permeable. Opacidades parenquimatosas en vidrio esmerilado de distribución periférica y peribroncovascular, que comprometen todos los lóbulos pulmonares. Algunas de ellas son condensante, más acentuado hacia las bases. También se identifican bandas parenquimatosas subpleurales de predominio bibasales. Quiste aéreo de 13 mm en el segmento superior del lóbulo inferior derecho. Esqueleto torácico sin lesiones traumáticas ni de aspecto agresivo.
Impresión diagnóstica: Examen sin evidencia de tromboembolismo pulmonar. Hallazgos altamente sugerentes de neumonía por COVID-19. Cardiomegalia con hipertrofia ventricular izquierda. Dilatación del tronco arteria pulmonar, que puede estar en el contexto de hipertensión pulmonar.